Tomografía computada de tórax
Descripción de hallazgos: Árbol traqueo-bronquial principal permeable. Pulmones sin imágenes de condensación. No han aparecido nuevos nódulos, los descritos en estudio previo se mantiene sin cambios. No se identifica uno de los nódulos paracisurales derechos de 4 mm descrito en estudio previo. Superficies pleurales y pericardio sin alteraciones. Leve dilatación ventricular izquierda. Grandes vasos mediastínicos de trayecto y calibre normales. No se observa linfonodos mediastínicos aumentados de tamaño. Esqueleto torácico sin lesiones traumáticas ni infiltrativas evidentes.
Impresión diagnóstica: Pequeños nódulos pulmonares bilaterales, con desaparición de uno paracisural derecho. Resto sin cambios respecto a estudio previo.